TC de tórax
Hallazgos: Árbol traqueo-bronquial principal permeable. En la región anterior del hemitórax izquierdo se aprecia una masa con densidad de partes blandas, ovalada, bien definida, que mide 72 x 96 x 118 mm en sus ejes transverso, anteroposterior y craneocaudal respectivamente, de aspecto relativamente homogéneo en este estudio sin medio de contraste, sin calcificaciones ni áreas quísticas evidentes. Contacta y desplaza levemente el corazón y los principales vasos mediastínicos. Contacta ampliamente con la pared torácica anterolateral sin compromerla. No se aprecia infiltración de estructuras vecinas con este estudio. Con el uso de contraste endovenoso no se observan áreas de necrosis. Pulmones sin imágenes de condensación ni nódulos sospechosos. Atelectasia parcial de los segmentos anterior y lingulares del LSI. Superficies pleurales y pericardio sin alteraciones. Corazón de tamaño normal. Grandes vasos mediastínicos de trayecto y calibre normales. No se observan linfonodos mediastínicos aumentados de tamaño. Fractura antigua arco costal posterior derecho de la 5ta costilla.
Impresión diagnóstica: Masa extrapulmonar en el hemitórax izquierdo hacia anterior que puede corresponder a un tumor fibroso pleural. Atelectasia pasiva del LSI.